Informe de TC de tórax

Hallazgos:
Tráquea y bronquios principales permeables y de calibre normal. Pulmones bien insuflados, atelectasia subsegmentaria aplanada en el lóbulo superior derecho (Imagen 107). No se observa derrame pleural. Imagen ovalada retroaórtica impresiona como receso pericárdico (variante). Corazón de tamaño normal. Grandes vasos mediastínicos de trayecto y calibre normal. Placas parietales calcificadas en arco aórtico. Ausencia de músculos pectorales derechos. Implante mamario a derecha sin alteraciones. Cambios degenerativos de columna vertebral.

Impresión:
Sin hallazgos de significado patológico.